TC de tórax
Descripción de hallazgos: Árbol tráqueo-bronquial principal permeable. Pulmones bien insuflados, sin imágenes de condensación ni nódulos sospechosos. No se observa derrame pleural ni neumotórax. Linfonodos mediastínicos de tamaño conservado. Grandes vasos mediastínicos de trayecto y calibre normal. Corazón de tamaño normal. No se observan lesiones óseas destructivas.
Impresión: Examen sin hallazgos de significado patológico.